TC DE TÓRAX

ANTECEDENTES CLÍNICOS:
Aneurisma de aorta abdominal.

DESCRIPCIÓN DE HALLAZGOS:
Tráquea y bronquios permeables. Dilatación bronquial cilíndrica en el lóbulo medio. Bandas atelectásicas basales bilaterales. No se observan nódulos o focos de condensación. Cisura ácigos como variante. Aorta torácica de trayecto conservado. Leve dilatación del cayado aórtico. Placas de ateroma parietales, algunas de ellas de morfología irregular en el cayado y aorta descendente. La aorta ascendente mide 32 mm, el cayado aórtico hasta 33 mm y la aorta descendente 28 mm. Arteria pulmonar de calibre conservado. Corazón de tamaño normal. No se observan adenopatías hiliares o mediastínicas. Linfonodos cervicales inferiores y axilares normales. Estructura ósea sin lesiones.

IMPRESIÓN DIAGNÓSTICA:
Aterosclerosis aórtica. Leve dilatación del cayado aórtico.